Tomografía computada de tórax

Hallazgos:
Árbol tráqueo bronquial principal permeable. Grandes vasos mediastínicos de calibre normal. Aorta levemente tortuosa con placas ateromatosas cálcicas. Nódulo pulmonar solido de 2 cm de diámetro, entre los segmentos basal posterior y lateral del lóbulo inferior izquierdo que contacta ampliamente la pleural adyacente, con pequeña imagen de enfisema adyacente. Nódulo de 3 mm en el segmento apical del lóbulo superior derecho. Nódulo pulmonar de 4 mm en el segmento basal lateral del lóbulo inferior derecho. Nódulo de 2 mm en el segmento basal posterior del lóbulo inferior derecho. Nódulo de 2 mm en el segmento basal anterior del lóbulo inferior derecho. Nódulo pulmonar de 2 mm en el segmento basal posterior y del lóbulo inferior izquierdo. No se observan linfonodos mediastínicos aumentados de tamaño. No se observa derrame pleural ni neumotórax. Silueta cardiaca de tamaño normal. No se observa derrame pericárdico. Espondilosis dorsal.

Impresión:
Nódulo pulmonar periférico en el lóbulo inferior izquierdo sospechoso de malignidad. Nódulos pulmonares bilaterales de características indeterminadas. Ateromatosis aórtica.